Informe de TC de tórax

Descripción de hallazgos:
Masa de contornos lobulados de 3,2 cm de diámetro en el segmento basal medial del lóbulo inferior derecho (medía 1,5 cm en control previo). Nódulo de 1 cm de diámetro en el segmento basal anterior del lóbulo inferior derecho (medía 0,5 cm en control previo). . Nódulo de 9 mm de diámetro en el segmento basal lateral del lóbulo inferior izquierdo (no ha variado significativamente con respecto a examen previo). Nódulo calcificado de 4 mm de diámetro en el segmento superior del lóbulo inferior izquierdo. Árbol traqueobronquial principal permeable. No se observa linfonodos mediastínicos aumentados de tamaño. Linfonodos calcificados en la ventana aortopulmonar. Grandes vasos mediastínicos sin alteraciones. Cámaras cardiacas de tamaño normal. No se observa derrame pleural. No se observa derrame pericárdico. El tejido paratraqueal izquierdo hiperdenso con el medio de contraste, que aparentemente corresponde a tejido tiroideo remanente, ha aumentado de tamaño con respecto a control previo.

Impresión:
Aumento de tamaño de las lesiones pulmonares del lobulo inferior derecho y del tejido tiroideo remanente paratraqueal izquierdo.